Tomografía computada de tórax

Descripción de hallazgos:
Árbol tráqueo bronquial principal permeable. No se observan focos de condensación ni nódulos pulmonares mayores a 4 mm. Superficies pleurales y pericardio sin alteraciones. Grandes vasos mediastínicos de calibre y trayecto habitual. Corazón de tamaño normal. No se observan linfonodos hiliares ni mediastínicos mayores a 10 mm. Tejido tímico sin nódulos. Esqueleto torácico sin lesiones destructivas.

Impresión:
Examen sin hallazgos de significado patológico.